INFORME DE TC DE TÓRAX

HALLAZGOS:
Arbol traqueobronquial principal permeable, con escasas secreciones endoluminales. No se observan imágenes de condensación. Enfisema paraseptal de predominio en los segmentos apicales. Bandas atelectásicas bibasales. Nodulo solido de 4 mm en el segmento basal anterior del lóbulo inferior derecho (imagen 87). Nodulo solido de 4 mm en el segmento lingular superior (imagen 74). Nodulo solido de 3 mm en el segmento medial del lóbulo medio (imagen 85) No se observa linfonodos mediastínicos aumentados de tamaño. Vasos mediastínicos de calibre normal. Corazón de tamaño normal. Linfonodo paracardíaco derecho de 6 mm.

IMPRESIÓN:
Pequeños nódulos pulmonares, de aspecto inespecífico. Leve enfisema paraseptal apical.